Tomografía computada de tórax

Hallazgos:
La masa de la pared torácica anterior derecha ha disminuido de espesor, actualmente mide 20 mm aproximadamente (medía 33 mm). El engrosamiento pleural del seno costofrenico anterior derecho ha disminuido, mide 17 mm de espesor (medía 30 mm). El engrosamiento pleural del seno costofrenico posterior derecho no ha variado significativamente (14 mm). El derrame pleural derecho no ha variado significativamente. No se observa linfonodos mediastínicos aumentados de tamaño. Cámaras cardíacas de tamaño normal. No se observa derrame pericárdico.

Impresión:
Control de mesotelioma con disminución de tamaño de las lesiones descritas.